TC de tórax

Hallazgos:
Árbol tráqueo-bronquial y sus bronquios principales se observan permeables. Pulmones adecuadamente insuflados. No se observan imágenes sugerentes de condensaciones. Patrón reticular focal en la periferia del segmento lateral del lóbulo medio. Bronquiectasias cilíndricas en lobulos inferiores. Nódulo pulmonar de 4,6 mm en el segmento superior del lóbulo inferior derecho. No se observa derrame pleural. No se observan signos de neumotórax. No se identifica linfonodos mediastínicos mayores a 10 mm. Calcificación parietal del tronco braquiocefálico, de la aorta descendente y de arterias coronarias de descendente anterior.

Impresión:
Pequeño foco reticular de aspecto intersticial en lóbulo medio, inespecifico. Bronquiectasias cilíndricas basales. Nódulo pulmonar derecho de naturaleza indeterminada. Ateromatosis de los vasos descritos y de arterias coronarias.